Descripción de hallazgos:
Tráquea y bronquios permeables. Parénquima pulmonar de estructura normal, sin focos de condensación ni nódulos mayores de 3 mm. Superficies pleurales normales, sin derrame. Grandes vasos de trayecto conservado. Placas de ateroma calcificadas en la pared aórtica. Aumento de calibre del tronco de la arteria pulmonar, mide 32 mm. Corazón de tamaño normal. Pericardio sin alteraciones. Linfonodos hiliares y mediastínicos normales. Tiroidectomía derecha. El lóbulo izquierdo levemente aumentado de tamaño. Incidentalmente, se observan dos nódulos dorsales superficiales posteriores a derecha de 2,9 y 2 cm de diámetro, de baja densidad, con aspecto de quistes cutáneos.

Impresión:
Aumento de calibre del tronco de la arteria pulmonar. Ateroesclerosis aórtica. Remanente tiroideo levemente aumentado de tamaño.